Tomografía computada de tórax

Hallazgos:
Árbol tráqueo-bronquial principal permeable. Focos de condensación bilaterales, de predominio basal y periférico, con algunas áreas de vidrio esmerilado. No se observan nódulos sospechosos. Superficies pleurales y pericardio sin alteraciones. No se observa derrame pleural. Corazón de tamaño normal. No se observa derrame pericárdico. Grandes vasos mediastínicos de trayecto y calibre normal. Ateromatosis de la aórtico y origen de la arteria subclavia izquierda. No se observa linfonodos mediastínicos aumentados de tamaño. Linfonodo paratraqueal inferior derecho calcificado. Espondilosis dorsolumbar.

Impresión diagnóstica:
Neumonía multifocal altamente sugerente de COVID-19 - Patrón típico.